Tomografía computada de tórax
Hallazgos: Árbol tráqueo-bronquial principal permeable. Grandes vasos mediastínicos de trayecto y calibre normal. Placas ateromatosas calcificadas en las paredes aorticas. Pulmones bien insuflados, sin imágenes de condensación. LOCALIZACION TIPO DIAMETRO (mm) Segmento apical LSD Solido 4 Segmento lateral LM Solido 3 Segmento anterior LSI Solido 4 Segmento basal posterior LII Solido 4 Segmento basal posterior LII Solido 3 No se observa derrame pleural. No se observa linfonodos mediastínicos aumentados de tamaño. Corazón de tamaño normal. Aorta alongada. En ventana osea no se observan lesiones.
Impresión: Nodulos pulmonares de aspecto indeterminado. Ateromatosis calcica aortica.